Informe de TC de tórax
Descripción de hallazgos: Árbol traqueo-bronquial principal permeable. Pulmones adecuadamente insuflados. Han aparecido algunas áreas de vidrio esmerilado en el segmento posterior del lóbulo superior derecho y un foco también de vidrio esmerilado periférico en el segmento apical del lóbulo superior derecho. Ha aparecido nódulo alargado de 8 mm en el segmento lateral del lóbulo inferior derecho (imagen 205). Los múltiples nódulos sólidos descritos no han presentado cambios respecto a estudio previo, siendo los de mayor tamaño de 6 mm del segmento superior del LID (imagen 162) y de 5 mm en el segmento medial del LM (imagen 139). Densidades nodulares centrolobulillares en los segmentos medial del lóbulo medio, basal anterior del lóbulo inferior derecho y superior del lóbulo inferior izquierdo. Superficies pleurales y pericardio sin alteraciones. Corazón de tamaño normal. Grandes vasos mediastínicos de trayecto y calibre normales. No se observa linfonodos mediastínicos aumentados de tamaño. No se visualiza la glándula tiroides. Esqueleto torácico sin lesiones traumáticas ni infiltrativas evidentes.
Impresión: Opacidades en vidrio esmerilado y pequeños nódulos centrolobulillares bilaterales de reciente aparición, pudieran ser de origen inflamatorio. Se sugiere controlar en 3 meses. Resto del examen sin cambios significativos.